Tomografía computada de tórax

Hallazgos:
Árbol traqueo-bronquial principal permeable. No se identifican imágenes de condensación. Dos pequeños nódulos del segmento basal posterior del LII (imagen 252) de 3 mm, no ha presentado cambios en su morfología ni tamaño. No han aparecido nuevos nódulos. Superficies pleurales el pericardio sin alteraciones. Corazón de tamaño normal. Grandes vasos mediastínicos de trayecto y calibre normales. No se observan linfonodos mediastínicos aumentados de tamaño. Pequeños linfonodos hiliares derechos, estables. Esqueleto torácico sin lesiones traumáticas ni infiltrativas evidentes. Reservorio de quimioterapia sobre el músculo pectoral mayor izquierdo, catéter con extremo distal en VCS. Pequeña hernia hiatal por deslizamiento.

Impresión:
Pequeños nódulos del LII, estables.